Informe de TC de tórax

Descripción de hallazgos:
Partiendo desde la región del cuello en íntimo contacto con el lóbulo tiroideo izquierdo, se observa una masa que se extiende hacia el mediastino posterior, rechazando la tráquea y el esófago, y en íntimo contacto con el cayado aórtico en su borde medial. Esta lesión mide 8,5 x 8,6 x 6,6 cm y con uso de contraste endovenoso, presenta captación heterogénea e intensa, similar al lóbulo tiroideo izquierdo del cual parece depender. No se observa un claro plano de clivaje con la tráquea ni el esófago. En el mediastino anterior se observa una masa de 5,1 x 2,6 cm de similares características en la lesión previamente descrita. Esta no presenta una unión visible con la tiroides y puede ser tejido ectópico en esta ubicación. Ateromatosis aórtica. Aumento del diámetro del tronco y la arteria pulmonar (3,4 cm.) Corazón de tamaño normal. Tráquea disminuída de calibre y rechazada por la masa mediastínica descrita previamente. No se observan focos de condensación ni nódulos pulmonares. Escasas imágenes reticulares periféricas inespecíficas. No se observa derrame pleural.

Impresión diagnóstica:
Masa mediastínica posterior que depende del lóbulo tiroídeo izquierdo. Masa mediastínica anterior de similares características. Es indispensable correlacionar histológica para descartar una lesión neoplásica.